Informe de TC de tórax

Hallazgos:
Los pequeños nódulos pulmonares visualizados en exámenes anteriores no han variado en su morfología ni tamaño. No han aparecido otros nódulos. Enfisema centrolobulillar y paraseptal sin variaciones. Arbol traqueobronquial principal permeable. En el mediastino no se aprecian infonodos aumentados de tamaño. Grandes vasos mediastínicos y cámaras cardíacas de tamaño normal.

Impresión:
Pequeños nódulos pulmonares sin variaciones al comparar con examen anterior de julio de 2009. Enfisema pulmonar.